Tomografía computada de tórax
Hallazgos: Árbol tráqueo-bronquial principal permeable, con bronquiectasias cilíndricas de predominio en lóbulo superior derecho. Pulmones bien insuflados, con imágenes de retículo intralobulillar y bonquiolectasias por tracción difusas, de predominio periférico y en ambas bases. No se observa panalización. Algunas imágenes quísticas aisladas bilaterales. No se observa derrame pleural. Se observan algunas adenopatías mediastínicas paratraqueales derechas inferiores de hasta 15 mm. Grandes vasos mediastínicos de trayecto y calibre normal. Placas ateromatosas calcificadas aórticas y coronarias. Corazón de tamaño normal. Hígado de bordes discretamente nodulares. Vesícula biliar con calcificaciones parietales o un cálculo grande en su interior. Tiroides aumentada de tamaño y con extensión al mediastino superior.
Impresión: Signos de enfermedad pulmonar difusa con patrón fibroso de posible UIP. Se sugiere considerar en el diagnóstico diferencial causas secundarias como alveolitis extrínseca. Linfonodos mediastínicos aumentados de tamaño, posiblemente en contexto de su enfermedad intersticial. Ateromatosis aórtica y coronaria. Bocio con extensión intratorácica.